Hallazgos: Vía aérea principal permeable. No se observa focos de condensación ni nódulos pulmonares mayores de 3 mm. Pequeño nódulo calcificado paracisural derecho, benigno. No se observa derrame pleural. Grandes vasos mediastínicos de calibre y trayecto conservados. Corazón de tamaño normal. Linfonodos mediastínicos de tamaño normal. Pequeñas hernias diafragmáticas posteriores con contenido adiposo. Esqueleto óseo sin lesiones destructivas.
Impresión: Examen sin evidencias de diseminación secundaria.